TOMOGRAFÍA COMPUTADA DE TÓRAX

DESCRIPCIÓN DE HALLAZGOS:
Tráquea permeable. Divertículos en la pared póstero-lateral derecha de la tráquea y adyacente al bronquio fuente izquierdo. Engrosamiento difuso de la pared bronquial. Amputación del bronquio para el lóbulo medio por lesión mal delimitada de densidad de partes blandas, que determina atelectasia parcial de este último. Bronquiolectasias en segmentos apical y basal medial del LID asociado a algunas imágenes de impactación mucosa y áreas de vidrio esmerilado hacia distal. No se observa focos de condensación. Silueta cardíaca aumentada de tamaño. Principales vasos mediastínicos de trayecto habitual. El tronco de la arteria pulmonar mide 24 mm de diámetro. Aneurisma de la aorta ascendente que alcanza 44 mm de diámetro. Ateromatosis aorto-coronaria. Leve derrame pericárdico. Superficies pleurales sin alteraciones. No se observa adenopatías mediastínicas. No se identifican lesiones óseas traumáticas ni destructivas en el esqueleto óseo visualizado.

IMPRESIÓN:
Amputación del bronquio para el LM por lesión de densidad de partes blandas, que determina atelectasia parcial de éste último. Puede ser de origen neoplásico. Signos de enfermedad de la vía áerea pequeña asociado a áreas de vidrio esmerilado que impresionan de origen inflamatorio-infeccioso. Cardiomegalia. Leve derrame pericárdico. Aneurisma de la aorta ascendente. Ateromatosis aorto-coronaria.